Tomografía computada de tórax

Descripción de hallazgos:
A nivel del mediastino y en ambos hilios se observan multiples adenopatías que forman conglomerados englobando las estructuras vasculares, sin invadirlas desde los niveles ganglionares cervicales más bajos, axilares, prevasculares, paraaórticas, paratraqueales, subcarinales y retrocrurales. Todos ellos han disminuido de tamaño con respecto a control previo. Leve engrosamiento peribroncovascular en el sector perihiliar de ambos pulmones (ha disminuido en relacion a control previo). Pequeño foco de densidades centrolobulillares en el segmento lateral del lobulo medio. Se observa además algunos nódulos en ambos campos pulmonares, dos de ellos con atenuación en vidrio esmerilado en el lóbulo inferior derecho que mide 2 mm y uno de aproximadamente 6 mm en segmento anterior del lóbulo superior derecho con pequeños nódulos de 4 mm subpleurales en lóbulo superior izquierdo y otro de 4 mm en el segmento apical del lóbulo inferior ipsi lateral. No se observan imágenes de condensación. Leve derrame pleural bilateral, mayor a izquierda donde presenta algunas imágenes sugerentes de organización y donde se observa engrosamiento nodular de la pleura parietal que realza con contraste. Aorta torácica y tronco supraaórticos de calibre normal, con algunas placas de ateromas calcificadas en el arco aórtico. Arteria pulmonar y sus ramas principales de calibre normal, permeables. Catéter-reservorio de quimioterapia yugular derecho, con extremo ubicado en vena cava superior. Corazón de tamaño normal sin derrame pericárdico. Arbol tráqueo bronquial de calibre normal. Permeable. Los segmentos visibles del abdomen muestran múltiples adenopatías retroperitoneales y lesiones focales hipodensas esplénicas.

Impresión diagnóstica:
Nódulos pulmonares bilaterales, de aspecto inespecífico. Pëqueño foco de densidades centrolobulillares en el lobulo medio. Pueden corresponder a bronquiolitis infecciosa. Derrame pleural bilateral, de mayor cuantía a izquierda con algunos signos de organización y engrosamiento de la pleura parietal izquierda con aspecto de implante secundario. Múltiples adenopatías mediastínicas, axilares, cervicales y retroperitoneales en el contexto de enfermedad de base.